TC de tórax

Descripción de hallazgos:
Arteria pulmonar de calibre normal, adecuadamente contrastada. No se observan defectos de llenado sugerentes de tromboembolismo pulmonar. Corazón aumentado de tamaño. Ateromatosis aórtica y de arterias coronarias. Clips quirúrgicos de revascularización miocárdica No se observan adenopatías mediastínicas. Traquea y bronquios permeables. Las imágenes quisticas basales izquierdas ya no presentan niveles hidroaereos decritos en examen previo. Ha progresado el compromiso intersticial basal derecho caracterizado por vidrio esmerilado y engrosamiento de septos inter e intralobulillares. Imágenes de panalización en ambos pulmones, especialmente en el lóbulo inferior derecho. Nódulos pulmonares bilaterales sin cambios No se observa derrame pleural. Calcificaciones pleurales en la superficie diafragmática izquierda.

Impresión:
Examen negativo para tromboembolismo pulmonar.